Informe de TC de tórax
Hallazgos: Árbol tráqueo-bronquial principal permeable. Pulmones bien insuflados, sin imágenes de condensación. Nódulo sólido de 5mm en segmento basal posterior del lóbulo inferior izquierdo, adosado a la superficie pleural (compatible con linfonodo intrapulmonar). No se observa derrame pleural. Grandes vasos mediastínicos de trayecto y calibre normal. Linfonodos mediastínicos paratraqueales derechos y aortopulmonar, de aproximadamente 10 mm los primeros y 7 mm el ultimo (medidos en el eje menor). Corazón de levemente aumentado de tamaño, con hipertrofia de la pared del ventrículo izquierdo. Calcificaciones valvulares de la aorta.
Impresión: Nódulo pulmonar izquierdo de naturaleza indeterminada, sugerente de linfonodo intrapulmonar.